Tomografía computada de tórax
Descripción de hallazgos: Examen técnicamente adecuado, con buena opacificación de la arteria pulmonar y sus ramas. Pequeño defecto de llene en la arteria de los segmentos basales izquierdos de menor tamaño que en examen previo. Ya no se observa el defecto de llene de las ramas subsegmentarias de la arteria pulmonar para el segmento superior del lóbulo inferior izquierdo. No se observan nuevos defectos de llene en el árbol arterial pulmonar compatibles con trombos. Tronco de la arteria pulmonar de 22 mm de diámetro. Cámaras cardiacas de tamaño conservado, con relación VD/VI < 1. Grandes vasos mediastínicos sin alteraciones. No se observan linfonodos mediastínicos aumentados de tamaño. Superficies pleurales y pericardio sin alteraciones. Árbol traqueo-bronquial principal permeable. Opacidad nodular en vidrio esmerilado en el segmento anterior del LSD, que contacta la pleura, de menor tamaño que en examen previo, actualmente mide 5 mm. Opacidades en vidrio esmerilado, centrolobulillares, de hasta 6 mm, en el segmento basal anterior del lóbulo inferior derecho.
Impresión: Opacidades en vidrio esmerilado en segmento basal anterior derecho, puede estar en contexto inflamatorio-infeccioso. Nódulo pulmonar del lóbulo superior derecho, de menor tamaño que en examen previo. Pequeño trombo de la arteria de los segmentos basales izquierdos de menor tamaño que en examen previo.